Hallazgos:
Árbol traqueo-bronquial principal permeable. No se observa imágenes de condensación. Opacidades en vidrio esmerilado peribroncovasculares y periféricas en el segmento apical del LSD. No se observa nódulos pulmonares sospechosos. Fino retículo subpleural bibasal, asociado a algunas bandas parenquimatosas, atelectasias subsegmentarias y pequeños nódulos calcificados, con una aisladas y bronquiolectasias, sin panalización. Superficies pleurales y pericardio sin alteraciones. Corazón de tamaño normal. Grandes vasos mediastínicos de trayecto y calibre normales. Placas de ateroma calcificadas en arterias coronarias. No se observa linfonodos mediastínicos aumentados de tamaño, algunos están calcificados. Esqueleto torácico sin lesiones traumáticas ni infiltrativas evidentes.

Impresión diagnóstica:
Opacidades en vidrio esmerilado en el LSD, pueden tener un origen inflamatorio. Leves cambios fibróticos pulmonares bibasales. Ateromatosis coronaria.